Informe de TC de tórax
Hallazgos: Árbol tráqueo-bronquial principal permeable. Grandes vasos mediastínicos de trayecto y calibre normal. Calcificaciones parietales del arco aórtico. Lesión de aspecto cicatricial con calcificaciones a nivel de la cisura menor. Hacia los segmentos basales posteriores se observan finas bandas atelectásicas asociadas a escasas bronquiectasias de aspecto secuelar. No se observa imágenes de condensación ni nódulos. No se observa derrame pleural. No se observa linfonodos mediastínicos aumentados de tamaño. Corazón de tamaño normal. Calcificaciones parietales de ambas coronarias.
Impresión: Imágenes residuales en la cisura menor y en los segmentos basales posteriores de ambos lóbulos inferiores concordantes con el antecedente de neumonia organizada. Ateromatosis cálcica aórtica y de arterias coronarias.